Tomografía computada de tórax
Descripción de hallazgos: Árbol tráqueo bronquial principal permeable. Enfisema paraseptal bilateral, mayor a derecha y tenue enfisema de distribución centro acinar bilateral apical. No se observan focos de condensación. Nódulo de 6 mm en el lóbulo superior derecho (imagen 157). Nódulo de 3 mm en el lóbulo superior izquierdo (imagen 249). No se identifica derrame pleural. Corazón de tamaño normal. Grandes vasos mediastínicos de trayecto y calibre conservado. Ateromatosis aórtica. No se observa linfonodos mayores a 10 mm. No se observa lesiones óseas traumáticas ni destructivas.
Impresión: Pequeños nódulos pulmonares inespecíficos. Ateromatosis aórtica.